Tomografía computada de tórax
Hallazgos: Examen técnicamente adecuado, con buena opacificación de la arteria pulmonar y sus ramas. Defecto de llene central compatible con trombo en la arteria para el segmento posterior del lóbulo inferior derecho. Tronco de la arteria pulmonar de 20 mm de diámetro. Cámaras cardiacas de tamaño conservado, con relación VD/VI < 1. Grandes vasos mediastínicos de calibre y trayecto habituales. Ateromatosis aórtica. No se observan linfonodos mediastínicos aumentados de tamaño. Superficies pleurales y pericardio sin alteraciones. Árbol traqueo-bronquial principal permeable. No se observa imágenes de condensación ni nódulos pulmonares sospechosos mayores de 6 mm. Bandas atelectásicas en el lóbulo superior derecho de aspecto residual. Esqueleto torácico sin lesiones infiltrativas evidentes. Hernia hiatal por deslizamiento. Imagen hipodensa renal derecha de 25 mm que puede corresponder a un quiste simple.
Impresión: Tromboembolismo pulmonar segmentario agudo derecho, sin evidencias de sobrecarga ventricular. Ateromatosis aórtica. Hernia hiatal. Imagen hipodensa renal que puede corresponder a un quiste simple.